TC de tórax
Hallazgos: Árbol traqueo-bronquial principal permeable, con engrosamiento de su pared y algunas secreciones mucosas. Pulmones adecuadamente insuflados, sin imágenes de condensación ni nódulos sospechosos. Granuloma calcificado de 5 mm en el lóbulo medio. Atelectasias subsegmentarias bibasales. Superficies pleurales y pericardio sin alteraciones. Corazón de tamaño normal. Leve calcificación de la válvula aórtica. Ateromatosis coronaria. Grandes vasos mediastínicos de calibre normal. Leve ateromatosis cálcica de la aorta torácica. Imágenes hipodensas en el lumen de las ramas de la arteria pulmonar para los segmentos apical, anterior y posterior del lóbulo superior derecho, con extensión a ramas subsegmentarias, también hay compromiso de la rama interlobar derecha, con extensión a la arteria para el lóbulo medio y la rama segmentaria superior del lóbulo inferior, compatibles con trombos. Tronco de la arteria pulmonar de calibre normal. No se observa linfonodos mediastínicos aumentados de tamaño. Espondilosis dorsolumbar. No se observa lesiones en el esqueleto torácico de aspecto agresivo. Pequeña hernia hiatal por deslizamiento. Pequeña lesión focal hepática hipervascular del segmento VI, con aspecto de hemangioma. Lesión de aspecto quístico cortical renal izquierda.
Impresión: Tromboembolismo pulmonar derecho lobar segmentario de aspecto agudo, sin signos de sobrecarga ventricular derecha. Ateromatosis aortocoronaria. Pequeña hernia hiatal.